Hallazgos:
Engrosamiento de paredes bronquiales. Dilataciones bronquiales cilíndricas, algunas centrales y otras periféricas asociadas a impactación mucosa en la vía aérea y numerosas opacidades nodulares centrolobulillares agrupadas o con morfología de árbol en brote. En los lóbulos inferiores se observan algunas opacidades con atenuación en vidrio esmerilado mal definidas, peribronquiales. Disminución de volumen con bronquiectasias en el subsegmento posterior del lóbulo superior izquierdo. Pequeños granulomas calcificados izquierdos. No se observan focos de condensación o nódulos sospechosos. Algunas atelectasias subsegmentarias bilaterales. Los cortes en espiración revelan algunas zonas con atrapamiento aéreo. Superficies pleurales normales. Aorta torácica y arteria pulmonar de calibre conservado.

Impresión:
Corazón de tamaño normal. Nódulo linfonodos mediastínicos e hiliares menores de 10 mm. Pequeña hernia hiatal. Estructura ósea sin lesiones destructivas o infiltrativas. Impresión: Bronquiectasias bilaterales e impactación mucosa de la vía aérea. Numerosos nódulos centrolobulillares bilaterales que corresponden a impactación mucosa y bronquiolitis infecciosa. Drenaje venoso anómalo parcial superior derecho. Pequeña hernia hiatal.